TC de tórax

Hallazgos:
Vía aérea principal permeable. Tubo endotraqueal con extremo a 4.4 cm de la carina. Persisten extensas opacidades en vidrio esmerilado y de relleno alveolar pulmonares difusas bilaterales, de predominio en los lóbulos inferiores. Respecto a estudio previo ha aumentado el compromiso de relleno alveolar en las regiones periféricas de los lóbulos inferiores y ha aparecido moderado neumotórax derecho. Tubo pleural derecho con extremo en el aspecto posterosuperior del espacio pleural derecho. No se observa derrame pleural. Grandes vasos mediastínicos de calibre y trayecto conservados. Corazón de tamaño normal. Moderado derrame pericárdico. Linfonodos mediastínicos de tamaño normal. Enfisema de las partes blandas de la pared torácica lateral derecha. Extenso edema difuso. Sonda enteral con extremo infradiafragmático.

Impresión diagnóstica:
Los hallazgos descritos a nivel del parénquima pulmonar son compatibles con compromiso infeccioso, con aumento del componente de relleno alveolar respecto a examen previo. Neumotórax derecho. Moderado derrame pericárdico.